Informe de TC de tórax

Hallazgos:
Vía aérea principal permeable. No se observa focos de condensación ni nódulos pulmonares sospechosos. No se observa derrame pleural. Grandes vasos mediastínicos de calibre normal. Corazón de tamaño normal. Linfonodos mediastínicos de tamaño normal. Reservorio de quimioterapia en pared torácica anterior derecha con catéter con extremo en aurícula derecha. Prótesis y expansores mamarios bilaterales.

Impresión:
Examen sin evidencias de diseminación macroscópica intratorácica.